Hallazgos: Examen técnicamente adecuado, con buena opacificación de la arteria pulmonar y sus ramas. No se observan defectos de llene en el árbol arterial pulmonar compatibles con trombos. Tronco de la arteria pulmonar de 24 mm de diámetro. Cámaras cardiacas de tamaño conservado, con relación VD/VI < 1. Grandes vasos mediastínicos sin alteraciones. Pequeñas placas parietales calcificadas en aorta. No se observan linfonodos mediastínicos aumentados de tamaño. Superficies pleurales y pericardio sin alteraciones. Árbol traqueo-bronquial principal permeable. Aumento de la densidad de las opacidades pulmonares, de actualmente predomina la condensación, con leve retracción broncovascular como signo de organización. Esqueleto torácico sin lesiones. Espondilosis dorsal.
Impresión: Examen sin evidencias de tromboembolismo pulmonar. Aumento de la densidad y signos de organización de las opacidades pulmonares.